TC de tórax
Hallazgos: Examen técnicamente adecuado, con buena opacificación de la arteria pulmonar y sus ramas. No se observan defectos de llene en el árbol arterial pulmonar compatibles con trombos. Tronco de la arteria pulmonar de 28 mm de diámetro. Cámaras cardiacas de tamaño conservado, con relación VD/VI < 1. Grandes vasos mediastínicos sin alteraciones. No se observan linfonodos mediastínicos aumentados de tamaño. Superficies pleurales y pericardio sin alteraciones. Árbol traqueo-bronquial principal permeable. Pequeños tapones mucosos en los bronquiolos subsegmentarios de ambos lóbulos inferiores. Pequeños focos de condensación - atelectasia subsegmentarios en segmento basales posteriores de ambos lóbulos inferiores, asociado a nódulos centrolobulillares en segmento basal posterior, lateral y anteromedial del lóbulo inferior izquierdo, algunos con distribución en árbol en brote. Tiroides de tamaño aumentado de forma global, de bordes convexos. Esqueleto torácico sin lesiones destructivas.
Impresión diagnóstica: Hallazgos compatibles con bronquiolitis bibasal, de predominio izquierdo, con pequeños focos de condensación - atelectasia. Se sugiere controlar. Bocio tiroideo.